DESCRIPCIÓN DE HALLAZGOS: Árbol tráqueo-bronquial principal permeable. Grandes vasos mediastínicos de trayecto normal. Tronco de arteria pulmonar de 33 mm. Resto de vasos mediastínicos de calibre normal. Pulmones sin imágenes de condensación ni nódulos sospechosos. No se observa derrame pleural. No se identifican adenopatías mediastínicas. Corazón de tamaño normal. No se observan lesiones óseas torácicas traumáticas o destructivas.
IMPRESIÓN: Examen sin hallazgos de diseminación endotorácica de su patología de base. Dilatación de la arteria pulmonar.